TC de tórax

Hallazgos:
Árbol traqueo bronquial principal permeable. Parénquima pulmonar sin imagen de condensación. Pequeño nódulo en segmento basal de lóbulo inferior izquierdo de 4 mm, sin cambios respecto a examen previo. Grandes vasos mediastínicos de trayecto y calibre normal. No se observan linfonodos mediastínicos aumentados de tamaño. Corazón de tamaño normal. Superficies pleurales y pericárdica sin alteraciones. No se observa derrame pleural. Esqueleto torácico sin alteraciones. Glándula tiroides aumentada de tamaño y con múltiples nódulos de hasta 16 mm. Catéter venoso central con extremo en vena cava superior y reservorio subcutáneo en pared torácica izquierda.

Impresión:
Nódulo pulmonar basal izquierdo sin cambios respecto a examen previo. Bocio multinodular.